Tomografía computada de tórax
Hallazgos: Árbol traqueo-bronquial permeable. Pulmones adecuadamente insuflados. Aumento de tamaño de todos los nódulos pulmonares con respecto a exámenes previos, por ejemplo, el mayor mide aproximadamente 21 mm peribroncovascular en el segmento basal lateral del lóbulo inferior derecho (imagen 194, previo 14 mm) y en el segmento anterior del lóbulo superior izquierdo de 25 mm (previo 20 mm). También han aparecido otros pequeños nódulos, p.ej. uno de 5 mm en el segmento anterior del lóbulo superior derecho (imagen 113). Lesiones cavitadas en los lóbulos superior derecho y medio sin cambios. Material de sutura en los lóbulos superiores y inferiores. Sin signos de neumotórax. Superficies pleurales y pericárdica sin alteraciones. Corazón de tamaño normal. Grandes vasos mediastínicos de trayecto y calibre normal. No se observa linfonodos mediastínicos mayor a 10 mm. Espondilosis dorsal. Esqueleto torácico sin lesiones traumáticas ni destructivas. Ha aparecido una masa sólida heterogénea de 39 x 36 mm en el músculo pectoral menor izquierdo. Reservorio quimioterapia en región pectoral izquierda con extremo de catéter en aurícula derecha.
Impresión diagnóstica: Nódulos pulmonares bilaterales, de mayor número y tamaño, compatibles con implantes secundarios. Masa sólida pectoral menor izquierda de aspecto secundario, no evidente en examen previo.